Hallazgos: Contraste adecuado de la arteria pulmonar y sus ramas, en este control no se observaron trombos. Tronco de la arteria pulmonar de calibre normal, mide 25 mm. Corazón de tamaño normal, no se observa derrame pericárdico. Aorta permeable y de calibre normal. Aumento de tamaño de la glándula tiroides. No se observaron adenopatías por criterio de tamaño. Sin derrame pleural. Vía aérea principal permeable. No se observa focos de condensación. El compromiso pulmonar bilateral ha disminuido de forma significativa, sólo persiste tenue vidrio esmerilado difuso lateral, mayor en las regiones medias y superiores y algunas bandas parenquimatosas paralelas a la superficie pleural. sin lesiones óseas de aspecto agresivo. Costilla cervical derecha articulando con el primer arco. Lesión focal hepática hipodensa de 8 mm periférica en el segmento VIII.
Impresión diagnóstica: Sin evidencias de tromboembolismo pulmonar. Vidrio esmerilado bilateral, concordante con la evolución de una neumonía viral, según antecedentes. Bocio difuso.